Informe de TC de tórax

Hallazgos:
Árbol tráqueo-bronquial principal permeable. Grandes vasos mediastínicos de calibre y trayecto normal. No se identifican focos de condensación ni nódulos mayores a 5 mm. Atelectasia en el segmento basal anterior derecho, sin imágenes de obstrucción bronquial asociada. Banda atelectásica en la língula y el LSD. Nódulo de 6 mm adyacente a la cisura menor. No se observan adenopatías mediastínicas. No se observa derrame ni engrosamientos pleurales. Esqueleto torácico sin lesiones traumáticas ni destructivas evidentes. Corazón de tamaño normal.

Impresión diagnóstica:
Atelectasia en el segmento anterior del LID. Banda atelectásica en la língula y LSD.